INFORME DE TC DE TÓRAX

Antecedentes clínicos del Ca testicular operado. Se dispone tomografía computada previa del 19 junio del 2017 para comparar. Hallazgos. Tráquea y bronquios de calibre normal, permeables. No se han agregado lesiones nodulares pulmonares ni áreas de condensación. Atelectasia subsegmentaria en lóbulo superior derecho y lóbulo inferior ipsilateral, así como en língula. Vidrio esmerilado peribronquial y centrolobulillar en segmentos de ambos lóbulos superiores e inferiores, asociado a discreto engrosamiento de las paredes bronquiales. No hay evidencias de derrame pleural. Corazón de tamaño normal. Cambios post quirúrgicos de cirugía de revascularización miocárdica con cerclajes esternales. Arteria pulmonar de calibre normal. Aorta de calibre y trayecto normales, con placas de la pared. Vena cava superior y tronco vasculares supraaórticos sin alteraciones. No se identifican adenopatías mediastínicas ni axilares. No hay evidencias de lesiones óseas.

IMPRESIÓN:
Control Ca testicular operado. Examen sin evidencias de compromiso metastásico por su enfermedad de base. Imágenes sugerentes de compromiso inflamatorio de la vía aérea periférica.